Descripción de hallazgos: Vía aérea central permeable. Parénquima pulmonar sin evidencias de condensación. Nódulo pulmonar subpleural en segmento basal posterior izquierdo de 4 mm, sin cambio de tamaño significativo respecto a estudio previo. Leve enfisema paraseptal con pequeña bula apical derecha de 10 mm. Grandes vasos de trayecto y calibre normales. No se observa derrame pleural. No se observan linfonodos mediastínicos aumentados de tamaño Corazón de tamaño normal. Tiroides de contornos lobulados con nódulos hipodensos asociados a calcificación.
Impresión: Pequeño nódulo pulmonar basal izquierdo de naturaleza indeterminada, sin cambios significativos. Nódulos tiroideos asociados a calcificación. Se sugiere estudio dirigido.